HALLAZGOS:
Tráquea y bronquios principales permeables, con secreciones adheridas a sus paredes. Pequeños nódulos pulmonares subcentimétricos, algunos calcificados, sin cambios. Imágenes aisladas de enfisema centrolobulillar, sin cambios. Grandes vasos mediastínicos de trayecto y calibre normales. Ateromatosis cálcica aórtica y coronaria. Corazón de tamaño normal. Pericardio fino. Ascenso de la cúpula frénica izquierda. No se observa linfonodos mediastínicos aumentados de tamaño. Catéter de quimioterapia con su extremo distal en vena cava superior.

IMPRESIÓN DIAGNÓSTICA:
Control de CA de colon operado. Pequeños nódulos pulmonares inespecíficos estables en tamaño. Ateromatosis aortocoronario.